Informe de TC de tórax

Descripción de hallazgos:
Válvula aórtica de morfología tricúspide, con leve calcificación de velos valvulares. Los diámetros de la raíz aórtica son (mm): Anillo 29 Senos 35 Unión seno tubular 29 Aorta ascendente tubular 32. Arco aórtico de calibre normal, con origen convencional para los troncos supraaórticos. ambas arterias subclavias y tronco innominado permeables sin estenosis significativas, con pequeñas placas parcialmente calcificadas. Placas de ateroma de superficie irregular en la aorta torácica descendente proximal. Leve dilatación de la aorta torácica descendente proximal, donde alcanza 38 mm, en su trayecto distal mide 26 mm. Acentuada tortuosidad de la aorta torácica descendente en su mitad distal. Arterias coronarias de origen convencional, con calcificación moderada a severa de la rama DA y circunfleja. Tráquea y bronquios principales permeables, pulmones bien insuflados, sin imágenes de condensación. Aumento difuso de la densidad del parénquima pulmonar en vidrio esmerilado. No hay derrame pleural ni pericárdico.

Impresión diagnóstica:
Ateromatosis de la aorta torácica, con placas de superficie irregular en segmento proximal de la aorta torácica descendente, dilatación fusiforme leve de la aorta torácica descendente proxima, y marcada tortuosidad a distal. Ateromatosis cálcica de arterias coronarias. Alteración pulmonar difusa con vidrio esmerilado difuso como hallazgo predominante, el diagnóstico diferencial es amplio, e incluye neumonía intersticial descamativa, reacción pulmonar a drogas, e infección por germen oportunista entre otras posibilidades